TC DE TÓRAX
HALLAZGOS: Árbol traqueo-bronquial principal permeable. Ha aparecido moderado derrame pleural derecho con atelectasia del segmento basal posterior del LID. No se observa nódulos ni engrosamiento pleural. Nódulo pulmonar subsólido de 5 mm en segmento anterior del LSI, ya presente en estudio previo, sin cambios (imagen 70). No han aparecido otros nódulos pulmonares. En la periferia del segmento inferior de la língula se identifica una pequeña malformación arteriovenosa cuya aferente es una rama de la arteria pulmonar y su eferente desemboca la vena pulmonar superior izquierda. Corazón de tamaño conservado. Pericardio sin alteraciones. Grandes vasos mediastínicos de trayecto y calibre normales. La masa de la mama derecha ha aumentado de tamaño alcanzando 55 mm en su eje mayor. Ulcera la superficie cutánea e invade el musculo pectoral mayor. Otro nódulo satélite hacia caudal ha aumentado de tamaño, mide 30 mm (antes 20 mm), invade el quinto cartílago costal derecho y la unión costocondral. Las adenopatías axilares derechas también han aumentado de tamaño hasta constituir un conglomerado de 38 x 32 mm que también invade el aspecto lateral del músculo pectoral menor otras adenopatías más pequeñas al menos contactan músculos intercostales. El nódulo ubicado en la tercera unión costoesternal derecha, adyacente a la cadena mamaria interna, también ha aumentado de tamaño e invade el cuerpo esternal. Han aparecido múltiples adenopatías mediastínicas prevasculares, paraaórticas, subaórticas, paratraqueales, cervicales bilaterales y la cadena mamaria interna izquierda. También se aprecia una adenopatía axilar izquierda de 12 mm. Además de la lesión descrita en el cuerpo esternal, no se identifica otras lesiones óseas traumáticas ni destructivas. Foco de enostosis en el cuerpo vertebral de T5.
IMPRESIÓN: Progresión del primario conocido, comprometiendo linfonodos mediastínicos, cervicales, de las cadenas mamarias y axilares bilaterales y la pared torácica, según lo descrito. Derrame pleural derecho moderado. Nódulo pulmonar izquierdo de aspecto indeterminado, estable. Pequeña MAV lingular.